Tomografía computada de tórax
Antecedentes clínicos de osteosarcoma. Se dispone tomografía computada del 26 de septiembre del 2017 para comparar. Hallazgos. Tráquea y bronquios de calibre normal, permeables. No se ha agregado lesiones nodulares pulmonares ni áreas de condensación. No hay evidencias de derrame pleural. Corazón de tamaño normal. Arteria pulmonar de calibre conservado. Aorta de calibre normal. Reservorio pectoral izquierdo, con extremo de catéter en vena cava superior. No se han agregado adenopatías en mediastino ni lesiones óseas destructivas. Microlitiasis renal bilateral.
Impresión diagnóstica: Examen sin evidencias de diseminación al tórax.